TC de tórax
Hallazgos: Adecuado contraste de arteria pulmonar y sus ramas principales. No se observa defecto de llene sugerente de trombos. Tronco de la arteria pulmonar de calibre normal, mide 24 mm. Corazón de tamaño conservado, con una relación ventrículo derecho- ventrículo izquierdo menor a 1. Aorta torácica permeable y de calibre normal. Árbol traqueo bronquial principal permeable. El foco de condensación con halo en vidrio esmerilado del segmento anterior del lóbulo superior derecho y un nódulo mixto del segmento lateral del lóbulo medio ha aumentado de tamaño. Las restantes lesiones secuela de infartos previos no han cambiado. Bandas atelectásicas en lóbulo superior e inferior derechos sin cambios. No evidencio derrame pleural. Superficies pleurales y pericárdicas sin alteraciones. Linfonodos mediastínicos de tamaño normal.
Impresión: Examen sin evidencia de tromboembolismo pulmonar aguda o crónica. Opacidad en vidrio esmerilado en lóbulo superior en segmento anterior derecho, de mayor tamaño que en examen previo, de posible naturaleza inflamatoria- infecciosa.